TC de tórax

Hallazgos:
Los nódulos pulmonares visualizados en examen previo no presentan cambios de morfología ni tamaño. El nódulo de mayor diámetro a derecha se ubica en el lóbulo medio mide 6 mm. y a izquierda en el segmento antero medial mide 5 mm. Superficies pleurales normales. Grandes vasos de configuración y calibre normal. Corazón de tamaño normal. Linfonodos mediastínicos sin alteración.

Impresión:
Nódulos pulmonares bilaterales sin cambios al comparar con estudio previo.